Informe de TC de tórax
Hallazgos: Árbol traqueo bronquial principal permeable. Parénquima pulmonar sin imágenes de condensación ni nódulos de aspecto sospechoso. Quistes pulmonares de 6 mm en el segmento apico posterior del lóbulo superior izquierdo y en el anterior del lóbulo superior derecho. Banda atelectásica subsegmentarias bibasales. Corazón de tamaño normal. No se observa derrame pericárdico. Dilatación del tronco de la arteria pulmonar, que mide hasta 30 mm, así como también de sus ramas principales. El diámetro AP/Aorta es mayor de 1. Algunas placas ateromatosas calcificadas de la aorta descendente. No se observa linfonodos mediastínicos aumentados de tamaño. Tiroides de aspecto heterogénea, con aumento de volumen de lóbulo izquierdo, el cual presenta un nódulo hipodenso de 9 mm de diámetro. Esqueleto torácico sin evidencia de lesión ósea destructiva. Algunos cambios degenerativos multisegmentarios de la columna dorsal.
Impresión: Signos de hipertensión pulmonar. Ateromatosis aórtica. Bocio, nódulo tiroideo.